TOMOGRAFÍA COMPUTADA DE TÓRAX

HALLAZGOS:
Árbol traqueobronquial principal permeable. Disminución de volumen con cambios postquirúrgicos en el campo pulmonar derecho. Engrosamiento nodular de 6 mm de la línea de sutura del lóbulo superior derecho (imagen 73), sin cambios. Nódulo de 15 mm en la línea de sutura del lóbulo inferior derecho y adyacente al bronquio segmentario medial basal (imagen 194) que en estudio previo medía 6 mm. Nódulo de 4 mm en lóbulo inferior derecho (imagen 208) sin cambios. Nódulo subpleural de 4 mm en lóbulo inferior izquierdo (imagen 175) sin cambios. Nódulo de 4 mm en lóbulo inferior izquierdo (imagen 225) sin cambios. No observo alteración de la pleura, ni el pericardio. En mediastino no se demostró adenopatías. No hay evidencia de lesiones óseas traumáticas ni destructiva. Calcificación ateromatosa leve del arco aórtico.

IMPRESIÓN:
Aumento de tamaño de nódulo del lóbulo inferior derecho, de aspecto neoplásico. Múltiples nódulos pulmonares indeterminados bilaterales que permanecen estables. Cambios postquirúrgicos del campo pulmonar derecho.